TC DE TÓRAX

ANTECEDENTES CLÍNICOS:
Neumonía evolución tórpida. No se cuenta con exámenes previos para comparar.

HALLAZGOS:
Tráquea y bronquios permeables, de calibre conservado. Leve engrosamiento bronquial en el lóbulo medio. Escasas imágenes de aumento de atenuación en vidrio esmerilado en los lóbulos superiores. Aumento atenuación en vidrio esmerilado peribronquial y pequeños nódulos centrolobulillares en el lóbulo medio que compromete principalmente el segmento lateral. No se observan nódulos sospechosos. Superficies pleurales normales, sin derrame. Grandes vasos del mediastino de trayecto y calibre conservado. Placas de calcio en el cayado aórtico y aorta descendente. Corazón de tamaño normal. No se observan linfonodos hiliares o mediastínicos aumentados de tamaño. No se identifican lesiones óseas. Vesícula sin distensión, con cálculos en su interior.

IMPRESIÓN DIAGNÓSTICA:
Las alteraciones visualizadas son compatibles con leves cambios inflamatorios en el parénquima pulmonar, mayores en el lóbulo medio. Colelitiasis como hallazgo incidental